Informe de TC de tórax
Hallazgos: Árbol traqueo bronquial principal permeable. Pulmones sin imágenes de condensación. Nódulo en vidrio esmerilado de 5 mm en el segmento medial del lóbulo medio (imagen 133) y nódulo sólido de 5 mm (imagen 92) en segmento anterior del lóbulo superior derecho, que no han variado de tamaño ni densidad respecto a examen previo. No han aparecido nuevos nódulos. Superficies pleurales y pericardio sin alteraciones. Corazón de tamaño normal. Grandes vasos mediastínicos de trayecto y calibre normales. No se observan linfonodos mediastínicos aumentados de tamaño. Esqueleto torácico sin lesiones destructivas.
Impresión: Nódulos pulmonares derechos, estables en tamaño respecto a examen previo.